Informe de TC de tórax

Descripción de hallazgos:
Se obtiene contraste adecuado de la arteria pulmonar y sus ramas. El tronco de la arteria pulmonar se observa de calibre normal. No se identifica defectos de llene sugerentes de trombo. Cámaras cardíacas de tamaño normal. La relación ventrículo derecho-ventrículo izquierdo es menor a 1. El árbol traqueobronquial se observa permeable. No se observa dilatación de las arterias bronquiales. Algunas placas calcificadas en las paredes aórticas. No se observa derrame pleural ni derrame pericárdico.

Impresión:
Examen negativo para tromboembolismo pulmonar.